TC de tórax
Hallazgos: Árbol traqueobronquial principal permeable. Engrosamiento difuso de las paredes bronquiales más evidente en lóbulos inferiores. Pulmones disminuidos de volumen, con alteración de la arquitectura caracterizada por panalización periférica de predominio basal, algunos focos de panalización peribroncovascular hacia lóbulo superior izquierdo, y pequeños focos de consolidación atelectásicos en segmentos basales de lóbulos inferiores. La atenuación del parénquima pulmonar es inhomogénea, con áreas de menor densidad que se hacen más evidentes en adquisición en espiración, consistente con atrapamiento aéreo. Con respecto a tomografía previa (año 2012) las áreas de panalización han aumentado levemente, y en dicho examen los focos de condensación periféricos basales no eran evidentes. No observo derrame pleural ni neumotórax. Corazón de tamaño normal. Grandes vasos mediastínicos de calibre conservado. No se demostró adenopatías mediastínicas. Leve dilatación del esófago torácico. En el abdomen superior se observan varios cálculos calcificados en la vesícula.
Impresión: Enfermedad pulmonar difusa fibrosa de patrón inconsistente con UIP, con elementos de afectación de la vía aérea, leve progresión con respecto a tomografía previa. Focos pequeños de consolidación en lóbulos inferiores, posiblemente de naturaleza inflamatoria infecciosa. Colelitiasis.